TC de tórax
Descripción de hallazgos: Vía aérea central permeable. Opacidades e vidrio esmerilado predominantemente periféricas en todos los lóbulos pulmonares, algunas de ellas con engrosamiento septal con aspecto de empedrado, con mayor compromiso a derecha. Focos de condensación periféricos en segmentos más posteriores. Leve enfisema paraseptal. Superficies pleurales y pericardio sin alteraciones. Dilatación del tronco de la arteria pulmonar, mide 35 mm. Resto de los grandes vasos mediastínicos sin alteraciones. Ateromatosis cálcica parietal en aorta descendente. Corazón de tamaño normal. Calcificaciones coronarias. No se observa adenopatías mediastínicas. Pequeña hernia hiatal por deslizamiento. No se observa lesiones óseas destructivas. Cambios degenerativos multisegmentarios de la columna cervico-dorsal, de mayor severidad en porción cervical baja. Signos de daño hepático y disminución de la densidad difusa. Aumento de tamaño del bazo, mide 17,7 cm.
Impresión: Hallazgos pulmonares altamente sugerentes de neumonía por COVID 19. Leve enfisema pulmonar. Dilatación de la arteria pulmonar, que puede estar en contexto de hipertensión pulmonar. Ateromatosis aorto-coronaria. Hernia hiatal. Signos de daño hepático crónico con esteatosis. Esplenomegalia.